Informe de TC de tórax
Hallazgos: Persisten nódulos observados en TC previos sin cambios significativos en su tamaño . Han aparecido dos pequeños nodulos en los lobulos superiores y uno en el lobulo inferior izquierdo, rodeados por un pequeño halo en vidrio esmerilado, que posiblemente corresponden a compromiso inflamatorio o impactación mucosa de via aerea pequeña. Escasas imágenes de enfisema paraseptal . Arbol traqueobronquial principal permeable. Placas de ateroma calcificadas en las paredes aórticas y vasos supraaórticos. Oclusión en el origen de la arteria subclavia izquierda con circulación a través de la vertebral de este mismo lado. No se observan linfonodos hiliares o mediastínicos aumentados de tamaño. Cámaras cardíacas de tamaño normal. Distensión del esófago con gas y contenido liquido.
Impresión: Pequeños nódulos pulmonares derechos sin cambios significativos. Aparicion de pequeños nodulos que posiblemente corresponden a compromiso inflamatorio de via aerea pequeña. Ateromatosis aórtica y de arterias coronarias. Oclusión de arteria subclavia izquierda.